TC de tórax
Hallazgos: Árbol traqueo-bronquial principal permeable. No se han agregado focos de condensación ni nódulos sospechosos. No han variado de forma significativa en extensión o densidad, las opacidades en vidrio esmerilado difuso peribroncovascular, de predominio bibasal, asociado a retículo, bronquiectasias y bronquiolectasias por tracción. El compromiso es relativamente simétrico y de distribución homogénea, asociado a pérdida volumen de los lóbulos afectados. No se observa panalización. No se observa derrame pleural. Corazón de tamaño normal. Pericardio sin alteraciones. El tronco de la arteria pulmonar mide 30 mm. El resto de los grandes vasos mediastínicos son de calibre conservado. Placas ateromatosas aórticas parcialmente calcificada en arco y segmento descendente. Tenue calcificación en el origen de la arteria subclavia izquierda y coronaria derecha. No se identifica linfonodos mediastínicos mayores de 10 mm. Persiste la dilatación esofágica distal. Esqueleto torácico sin lesiones traumáticas ni destructivas evidentes. Espondilosis dorsal leve. Las imágenes del abdomen no se identifica placas de ateroma en el origen del tronco celíaco.
Impresión diagnóstica: Enfermedad pulmonar intersticial difusa, compatible con NSIP de predominio fibrosa, estable. Leve dilatación del tronco arteria pulmonar, similar estudio previo. Ateromatosis aórtica, de vasos supraaórticos y arteria coronaria derecha. Resto sin cambios.